INFORME DE TC DE TÓRAX

DESCRIPCIÓN DE HALLAZGOS:
Se obtiene contraste adecuado de la arteria pulmonar y sus ramas. No se observa defectos de llene sugerentes de trombo. El tronco de la arteria pulmonar se observa de calibre normal. Cámaras cardiacas de tamaño normal. Relación ventrículo derecho-ventrículo izquierdo menor a uno. No se observa focos de condensación pulmonar. Árbol traqueobronquial principal permeable. Costilla intratorácica derecha.

IMPRESIÓN:
Sin evidencias de tromboembolismo pulmonar actual.